Hallazgos:
Leve artefacto de movimiento respiratorio, que degrada la calidad de la imagen. Adecuado contraste de arteria pulmonar y ramas principales. No se observa de llene sugerentes de trombos. Tronco de la arteria pulmonar de calibre normal, mide 28 mm. Corazón de tamaño conservado, con una relación VD-VI menor a uno. Calcificaciones valvulares mitrales, la que en relación al velo posterior presenta una imagen nodular sólida de aproximadamente 14 x 14 mm, que protruye hacia el lumen de la aurícula izquierda. No se observa derrame pericárdico. Aorta de calibre conservado, con placas de ateroma parcialmente calcificadas parietales y en troncos supraaórticos. Linfonodos periesofágicos izquierdos de hasta 7 mm. Tráquea y bronquios fuentes permeables. Bronquiectasias cilíndricas y quísticas en el lóbulo superior izquierdo, asociado a signos de disminución de volumen, sin cambios. En el segmento apical del lóbulo superior derecho se identifica un nódulo cavitado de 17 mm, no visible en examen previo. Pequeño nódulo pulmonar de 3 mm en segmento lingular inferior, estable en tamaño. Imágenes quísticas pulmonares bilaterales, sin variaciones. Algunas opacidades en vidrio esmerilado bibasales, que pudieran ser de origen hipoventilatorio. Fenómenos atelectásicos bibasales. Derrame pleural laminar izquierdo.

Impresión:
Examen sin evidencias de tromboembolismo pulmonar. Masa valvular mitral, sugerente de vegetación. Nódulo cavitado en el lóbulo superior derecho, que pudiera corresponder a émbolo séptico o a lesión neoplásica. Bronquiectasias y atelectasia parcial del lóbulo superior izquierdo, de aspecto secuelar, sin cambios. Ateromatosis cálcica aórtica y de troncos supraaórticos.